TOMOGRAFÍA COMPUTADA DE TÓRAX

HALLAZGOS:
Tubo endotraqueal bien posicionado a 39 mm de la carina. Vía aérea central permeable. Han disminuido de tamaño los focos de condensación y de vidrio esmerilado bilaterales, persistiendo en similar distribución. Atelectasias basales bilaterales mayor a izquierda, de menor extensión que en examen previo. Disminución del derrame pleural bilateral, actualmente de mínima cuantía a derecha y leve a izquierda. No se observa neumotórax. Corazón de tamaño normal. Sin derrame pericárdico. Calcificaciones coronarias. Grandes vasos mediastínicos permeables, de calibre normal. Ateromatosis aórtica parcialmente calcificada. Catéteres yugulares derechos con extremos distales en aurícula derecha y catéter venoso central de inserción periférica derecho con extremo en confluencia de vena braquiocefálica derecha. Pequeñas adenopatías pericardio-frénicas y de la cadena mamaria interna derecha, sin variaciones. Dos sondas enterales avanzadas a abdomen. Nódulos tiroideos bilaterales. Acuñamiento de L1.

IMPRESIÓN:
Disminución de la focos de condensación y vidrio esmerilado bilaterales y del derrame pleural. Resto del examen sin variaciones significativas.